INFORME DE TC DE TÓRAX
HALLAZGOS: Estudio limitado por falla técnica de sensor electro-cardiográfico al momento del estudio. En estas condiciones: La aorta torácica se visualiza de calibre normal, con moderada ateromatosis mixta del arco y tronco supraaórticos, no se visualiza flap de disección ni hematoma mural. No observo dilataciones aneurismáticas. Arterias coronarias moderadamente calcificadas. Corazón de tamaño normal. La arteria pulmonar se observa permeable en su región central. Pulmones moderadamente insuflados, atelectasia cicatricial del lóbulo superior izquierdo. Enfisema pulmonar de carácter leve. No observo derrame pleural ni pericárdico. Fractura consolidada del quinto arco costal posterior izquierdo.
IMPRESIÓN: Moderada ateromatosis aórtica, sin evidencia de síndrome aortico agudo. Atelectasia cicatricial lóbulo superior izquierdo. Leve enfisema.